TOMOGRAFÍA COMPUTADA DE TÓRAX
DESCRIPCIÓN DE HALLAZGOS: Árbol traqueo-bronquial principal permeable. Engrosamiento de las paredes bronquiales bilateral, especialmente en los lóbulos superiores. Impactaciones mucosas de la vía aérea distal. Leve disminución de calibre del bronquio intermedio, sin variaciones. Cambios cicatriciales y algunas bronquiectasias en la región central del lóbulo superior derecho. Imágenes micronodulares bilaterales de distribución centrolobulillar, de predominio en los lóbulos superiores. Enfisema centrolobulillar bilateral. No se observa compromiso de tipo intersticial del parénquima pulmonar. No se observa imágenes de condensación. Nódulos pulmonares bilaterales, el ubicado en lóbulo inferior izquierdo de 5 mm (imagen 144) de menor tamaño (medía 6 mm), el resto sin variación significativa de tamaño respecto a examen previo. Superficies pleurales y pericardio sin alteraciones. Corazón de tamaño normal. Grandes vasos mediastínicos de trayecto y calibre normales. Placas de ateroma calcificadas en aorta torácica. Linfonodos mediastínicos de tamaño normal, algunos calcificados. Dilatación esofágica en tercio medio y distal. Focos escleróticos en arcos costales izquierdos y vertebrales dorsales, el mayor en los elementos posteriores de T1, sin cambios respecto a examen previo. Secuelas de fracturas costales anteriores izquierdas. Tiroides heterogénea, con nódulos calcificados bilaterales.
IMPRESIÓN: Examen sin cambios significativos.